HALLAZGOS:
Tráqueo y bronquios principales permeables. Pulmones adecuadamente insuflados. En el segmento posterior del lóbulo superior derecho se observa foco de condensación de 17 mm. con base pleural, con engrosamiento intersticial adyacente y bronquiectasias por tracción, que puede ser cicatricial-organizado. Múltiples pequeños focos de condensación peribronquial en ambos lóbulos inferiores, con árbol en brote y engrosamiento peribronco vascular moderado e impactación mucosa de la vía aérea, asociado a área en vidrio esmerilado. Condensación y atelectasias basales bilaterales mayor a izquierda. Enfisema centrolobulillar de predominio en lóbulos superiores. Nódulo intercisural derecho de 7 mm. sugerente de linfonodo (imagen 74). Derrame pleural bilateral mayor a izquierda, leve, sin signos de tabicación. Pericardio con líquido levemente aumentado en cuantía. Corazón de tamaño levemente aumentado. Grandes vasos mediastínicos de calibre y trayecto conservado. Placas ateromatosas calcificadas en aorta coronarias y ramas supraaórticas. Adenopatía subcarinal de 16 mm. No se observan evidentes adenopatías hiliares. Esqueleto torácico sin lesiones traumáticas ni infiltrativas evidentes. Acuñamiento del cuerpo vertebral de T11, con mayor probabilidad secundario a osteopenia.

IMPRESIÓN DIAGNÓSTICA:
Focos de condensación basales bilaterales compatibles con neumonía. Por la distribución de las lesiones considerar etiología aspirativa. Leve derrame pleural, mayor a izquierda. Enfisema pulmonar. Ateromatosis aórtica coronaria y de ramas supraaórticas.